TC de tórax
Hallazgos: Árbol traqueo-bronquial principal permeable. En particular no se observan signos de rotura de la vía aérea principal. Leve engrosamiento las paredes bronquiales y tapones mucosos subsegmentarios en todos los lóbulos pulmonares. No se observa imágenes de condensación ni nódulos sospechosos. Tampoco se identifica derrame pleural ni neumotórax. Pericardio fino. Corazón de tamaño normal. Grandes vasos mediastínicos de trayecto y calibre normales. No se observan linfonodos mediastínicos aumentados de tamaño. Esófago de calibre y trayecto habitual, sin evidencia de filtración hacia el mediastino del medio de contraste administrado en forma oral, ni colecciones adyacentes que sugieran rotura. Extensa neumomediastino que se extiende por los compartimentos ante la medio posterior del mediastino. Extenso enfisema subcutáneo que diseca los distintos planos musculares de la pared torácica anterior y posterior, así como cervicales bajos. Esqueleto torácico sin lesiones óseas traumáticas ni destructivas.
Impresión diagnóstica: Extenso neumomediastino y enfisema del celular subcutáneo cervical y de la pared torácica, sin un factor causal evidente por este método. Engrosamiento de las paredes bronquiales y tapones mucosos en contexto de enfermedad de la vía aérea pequeña conocida.